Tomografía computada de tórax
Antecedentes: Neoplasia de colon. Comparación: Tomografía de 14 de noviembre de 2018.
Hallazgos: Tráquea y bronquios permeables. Parénquima sin focos de condensación ni nódulos sospechosos. Pleura normal. Aorta torácica trayecto y calibre normal. Arteria pulmonar de calibre conservado. Corazón normal. Esófago sin alteraciones. Linfonodos mediastínicos e hiliares de tamaño normal. Pequeña hernia diafragmática posterior derecha. Estructura ósea: Leves cambios degenerativos de columna dorsal. Pared torácica. tenues calcificaciones periarticulares en el hombro derecho.
Impresión: Sin evidencia de diseminación torácica.